Informe de TC de tórax

Hallazgos:
Examen técnicamente adecuado, con buena opacificación de la arteria pulmonar y sus ramas. No se observan defectos de llene en el árbol arterial pulmonar compatibles con trombos. Tronco de la arteria pulmonar de 27 mm de diámetro, normal. Cámaras cardiacas de tamaño conservado, con relación VD/VI < 1. Stents coronarios en ADA y DP. Aorta de calibre normal. Placas parietales parcialmente calcificadas. No se observa adenopatías mediastínicas. Moderado neumomediastino, con gas disecando hasta planos cervicales. Neumotórax derecho de moderada cuantía. Leve derrame pleural bilateral, mayor a izquierda. Atelectasia pasiva de lóbulos inferiores. No se observa imágenes de condensación ni nódulos sospechosos. Árbol traqueo-bronquial principal permeable. Esqueleto torácico sin lesiones traumáticas ni infiltrativas evidentes. Catéter venoso yugular derecho con extremo insinuado en atrio ipsilateral. Algunas burbujas de gas intrarraquídeas, impresionan epidurales.

Impresión:
Examen sin evidencias de tromboembolismo pulmonar. Neumotórax derecho de moderada cuantía. Derrame pleural bilateral de leve cuantía, con atelectasia pasiva de lóbulos inferiores. Neumomediastino. Ateromatosis aortica.